TC de tórax

Descripción de hallazgos:
Examen técnicamente limitado por artefacto de movimiento respiratorio. Existe adecuada opacificación de la arteria pulmonar y sus ramas. Defecto de llene de la rama subsegmentaria basal lateral del lóbulo inferior derecho con falta de opacificación hacia distal. Tronco de la arteria pulmonar de 31 mm de diámetro. Corazón aumentado de tamaño, principalmente expensas de las cámaras cardíacas izquierdas, con relación VD/VI < 1. No se identifica derrame pericárdico. Aorta torácica de calibre conservado con gruesas calcificaciones parietales marginales. Ateromatosis de vasos supraaórticos y arterias coronarias. Adenopatía hiliar izquierda de 10 mm, inespecífica. Moderado derrame pleural bilateral. Árbol traqueo-bronquial principal permeable. Leve engrosamiento las paredes bronquiales. Engrosamiento septal bilateral de predominio en ambas bases. Foco de condensación basal posterior derecho, en relación a la oclusión de la rama subsegmentaria correspondiente, que podría estar en contexto de infarto pulmonar. Atelectasias subsegmentarias bibasales. Secuelas de fracturas costales bilaterales. Acentuados cambios degenerativos de las articulaciones glenohumerales bilaterales.

Impresión:
Defecto de llene compatible con tromboembolismo pulmonar subsegmentario basal lateral derecho asociado a una imagen de condensación pulmonar que podría estar en contexto de pequeño infarto. Signos de congestión pulmonar. Derrame pleural bilateral. Cardiomegalia. Ateromatosis aorto-coronaria y de vasos supraaórticos. Aumento del calibre del tronco de arteria pulmonar. Secuela de fracturas costales bilaterales. Severos cambios degenerativos de las articulaciones glenohumerales.